Tomografía computada de tórax
Hallazgos: Tráquea y bronquios principales permeables, de calibre conservado. Nódulo del lóbulo superior derecho mide 8 mm versus 5 mm en estudio previo (imagen 53). Nódulo alargado del lóbulo medio mide 5 mm versus 4 mm en estudio previo (imagen 82). Nódulo de la língula mide 5 mm versus 2 mm en estudio previo (imagen 91). Dos nódulos cisurales en el campo derecho (imagen 85) miden 3 mm y no han variado, compatibles con linfonodos. Cicatriz parenquimatosa en el lóbulo inferior izquierdo, con un área de engrosamiento con densidad partes blandas en su espesor, que mide aproximadamente 14 mm de diámetro, plana, y que no ha variado respecto a estudio previo. Aorta y arteria pulmonar de calibre normales. No observo adenopatías en mediastino. Calcificación de arterias coronarias.
Impresión: Nódulos pulmonares bilaterales que han aumentado de tamaño con respecto a control previo, compatibles con implantes. Área de engrosamiento de relación a cicatriz en lóbulo inferior izquierdo, estable, sugerente de cambios cicatriciales. Ateromatosis coronaria.